TOMOGRAFÍA COMPUTADA DE TÓRAX
HALLAZGOS: Árbol traqueo-bronquial principal permeable. Algunas bronquiectasias cilíndricas y una imagen quística de aspecto simple de 9 mm en el segmento basal posterior del lóbulo inferior derecho. Leve enfisema paraseptal. No se observa imágenes de condensación ni nódulos pulmonares sospechosos mayores de 6 mm. atelectasias subsegmentarias en el segmento basal posterior derecho. Superficies pleurales y pericardio sin alteraciones. Corazón de tamaño normal. Grandes vasos mediastínicos de trayecto y calibre normales. No se observa linfonodos mediastínicos aumentados de tamaño. Esqueleto torácico sin lesiones infiltrativas evidentes. Cálculo menor de 3 mm en el tercio medio del riñón derecho, no obstructivo.
IMPRESIÓN: Bronquiectasias cilíndricas en el segmento basal posterior del lóbulo inferior derecho, probablemente secuelar. Leve enfisema pulmonar. Nefrolitiasis derecha no obstructiva.